Informe de TC de tórax

Hallazgos:
Examen técnicamente adecuado, con buena opacificación de la arteria pulmonar y sus ramas. No se observan defectos de llene en el árbol arterial pulmonar compatibles con trombos. Tronco de la arteria pulmonar de 25 mm de diámetro. Cámaras cardiacas de tamaño conservado, con relación VD/VI < 1. Pericardio sin alteraciones. Grandes vasos mediastínicos sin alteraciones. Como variante anatómica, la arteria vertebral izquierda, nace directamente del arco aórtico. No se observan linfonodos mediastínicos aumentados de tamaño. Derrame pleural derecho de moderada cuantía sin signos de tabicación. Áreas de engrosamiento pleural ipsilateral y basal izquierdo. Árbol traqueo-bronquial principal permeable. Atelectasia parcial del lóbulo medio y lobar del LID. Nódulo hipodenso de 24 mm basal derecho en el espesor de la atelectasia del LID. Bandas atelectasicas subsegmentarias apicales derechas, en la língula y basales izquierdas. No se observan imágenes de condensación ni nódulos sospechosos. Esqueleto torácico sin lesiones. Aumento difuso de la glándula tiroides.

Impresión:
Examen negativo para tromboembolismo pulmonar. Nódulo hipodenso de 24 mm basal derecho Derrame pleural derecho moderado asociado a áreas de engrosamiento pleural. Atelectasia pasiva del LM y LID.